Hallazgos:
Tráquea y bronquios principales permeables. Derrame pleural bilateral de moderada cuantía, asociado a atelectasia casi completa de ambos lóbulos inferiores y parcial del lóbulo medio. En el parénquima pulmonar se observa un foco de relleno alveolar nodular, de contornos irregulares, localizado en el segmento anterior del lóbulo superior izquierdo. No se identifican otros focos de condensación ni nódulos pulmonares mayores a 4 mm en los lóbulos insuflados. No observo signos de fibrosis pulmonar. Pericardio sin alteraciones. Corazón aumentado de tamaño a expensas de cavidades derechas. El tronco de la arteria pulmonar mide hasta 39 mm de calibre y se encuentra permeable. Aorta permeable y de calibre conservado. Ateromatosis parcialmente calcificada aórtica. No se identifican linfonodos mediastínicos mayores a 10 mm. No se observan lesiones óseas traumáticas ni destructivas. Cambios degenerativos de la columna dorsal. Nódulo tiroideo paraístmico izquierdo.

Impresión:
Derrame pleural moderado bilateral, asociado a atelectasias de los lóbulos inferiores y medio. Foco de condensación del lóbulo superior izquierdo, que pudiese estar en contexto inflamatorio-infeccioso, pero no se descartan otras etiologías. Se sugiere controlar. Cardiomegalia. Signos de hipertensión pulmonar. Ateromatosis aórtica.